TOMOGRAFÍA COMPUTADA DE TÓRAX
DESCRIPCIÓN DE HALLAZGOS: Árbol tráqueo-bronquial principal permeable. Bronquiectasias cilíndricas y finos tractos lineales de aspecto residual en el lobulo medio. Traqueocele de 2 cm de diámetro en relación a la pared posterolateral derecha de la traquea proximal. Grandes vasos mediastínicos de trayecto y calibre normal. Escasas placas calcificadas en las paredes aorticas. Nódulo de 5 mm de diámetro en el segmento superior del lobulo inferior derecho. Nódulo de 2 mm de diámetro en el segmento anterior del lobulo superior derecho, adyacente a la cisura menor. No se observa derrame pleural. No se observa linfonodos mediastínicos aumentados de tamaño. Corazón de tamaño normal.
IMPRESIÓN DIAGNÓSTICA: Sin evidencias de enfermedad pulmonar difusa. Pequeños nodulos pulmonares de naturaleza indeterminada. Bronquiectasias cilindricas en lobulo medio.